Tomografía computada de tórax

Antecedentes:
Obs tumor esofágico.

Descripción de hallazgos:
Tráquea y bronquios permeables, de calibre conservado. Leve disminución de volumen del lóbulo inferior izquierdo asociado bandas parenquimatosas de aspecto atelectásico. No se observan focos de condensación ni nódulos sospechosos. Superficies pleurales normales, sin derrame. Grandes vasos del mediastino de trayecto y calibre normal. Placas de calcio la pared aórtica y en arterias coronarias. Corazón de tamaño normal. Gruesas calcificaciones en el anillo de la válvula mitral. No se observan linfonodos mediastínicos o hiliares aumentadas de tamaño. En el lumen del esófago distal se observa una masa de 5 cm de diámetro, heterogénea sin uso de contraste por gruesas calcificaciones en su espesor, que se ubica adyacente a la unión gastroesofágica. El esófago a este nivel se observa dilatado, sin embargo su pared está bien delimitada. No hay evidencias de invasión de estructuras vecinas. No se observan adenopatías abdominales. No se identifican lesiones óseas.

Impresión diagnóstica:
Masa endoluminal del esófago distal.